TC DE TÓRAX

HALLAZGOS:
Árbol traqueobronquial principal permeable. Grandes vasos mediastínicos de trayecto y de calibre normal. Pulmones adecuadamente insuflados, sin imágenes de condensación ni nódulos. No se observan linfonodos mediastínicos aumentados de tamaño. No se observa derrame pleural ni neumotórax. Corazón de tamaño normal. No se observa derrame pericárdico.

IMPRESIÓN DIAGNÓSTICA:
Control de cáncer testicular operados sin hallazgos de significado patológico.